INFORME DE TC DE TÓRAX
HALLAZGOS: Árbol tráqueo bronquial principal permeable. No se observan focos de condensación. Nódulos pulmonares pequeños (al menos 5), no mayores de 4 mm, el mayor de ellos en el lóbulo medio. Masa ovalada basal derecha, de contorno bien definido, que mide 10 x 7.5 x 5.9 cm, con calcificaciones en su espesor y de estructura heterogénea con uso de contraste. Esta lesión se apoya extensamente en la superficie pleural y presenta una fina prolongación anterior hacia la pleura (cola pleural). No se observan signos sospechosos de invasión de la pared torácica y el parénquima adyacente se aprecia desplazado y atelectásico. Grandes vasos mediastínicos son de trayecto conservado. Aorta ascendente mide 34 mm, descendente 24 mm y tronco de la arteria pulmonar 31 mm. Presenta múltiples placas ateromatosas calcificadas en cayado de la aorta y arterias coronarias. No se observa derrame pleural ni pericárdico. Silueta cardiaca de tamaño normal. Linfonodos mediastínicos aumentados de tamaño. Esqueleto óseo presenta una lesión destructiva en el cuerpo vertebral T7 con masa de partes blandas asociada que compromete los elementos posteriores en el lado derecho y el canal raquideo. Se observa un pequeño nódulo de 4 mm en segmento basal lateral izquierdo ------------------
IMPRESIÓN: Masa torácica basal derecha, que si bien puede corresponder a una lesión neoplásica secundaria, plantea el diagnóstico diferencial con un Tumor fibroso pleural. Se sugiere considerar estudio histológico. Pequeños nódulos pulmonares de naturaleza indeteminada. Lesión lítica que compromete cuerpo vertebral de de T7 de aspecto metastático. Ateromatosis aórtica y coronaria.